Tomografía computada de tórax
Hallazgos: Examen técnicamente adecuado, con buena opacificación de la arteria pulmonar y sus ramas. Defecto de llene y leve dilatación de la rama para el segmento basal posterior del lóbulo inferior derecho, compatible con trombo. Tronco de la arteria pulmonar de 25 mm de diámetro. Cámaras cardiacas de tamaño conservado, con relación VD/VI < 1. Calcificaciones coronarias. Grandes vasos mediastínicos sin alteraciones. No se observan linfonodos mediastínicos aumentados de tamaño. Superficies pleurales y pericardio sin alteraciones. Árbol traqueo-bronquial principal permeable. Pulmones adecuadamente insuflados, sin imágenes de condensación. Nódulo sólido subpleural de 7 mm en lóbulo medio (imagen 213), con características de linfonodo intrapulmonar. Bandas atelectásicas en ambos lóbulos inferiores. Esqueleto torácico sin lesiones traumáticas ni infiltrativas evidentes.
Impresión: Tromboembolia pulmonar de la rama segmentaria basal posterior derecha, sin signos de sobrecarga ventricular.